Tomografía computada de tórax

Hallazgos:
Vía aérea principal permeable. Opacidad seudonodular y posiblemente residual del lóbulo superior derecho, de 4 mm (imagen 37). Nódulo de 8 mm en lóbulo inferior derecho (imagen 140). Nódulo de 4 mm en lóbulo inferior derecho (imagen 126). Las imágenes descritas no presentan variación respecto a estudio previo y no se identifican nuevos nódulos sospechosos en este examen. No se observan focos de condensación. No hay derrame ni engrosamientos pleurales. Corazón de tamaño normal. Grandes vasos del mediastino de calibre normal. Ateromatosis aórtica. No se identifican adenopatías mediastínicas. Espondilosis, discopatía degenerativa y artrosis facetaría multisegmentarias. No se identifican lesiones óseas destructivas.

Impresión diagnóstica:
Nódulos pulmonares derechos sin cambios significativos. Ateromatosis aórtica.